Tomografía computada de tórax

Descripción de hallazgos:
Tráquea y bronquios permeables, de calibre conservado. Aumento de atenuación en vidrio esmerilado bilateral difuso mayor en las regiones medias y superiores de ambos pulmones, asociado a escaso patrón reticular, sin evidente fibrosis. No se observan nódulos pulmonares sospechosos. No se observa derrame pleural. Placa pleural derecha con una calcificación en su espesor, aislada. Grandes vasos mediastínicos de trayecto y calibre conservado. Arterioesclerosis aórtica. Linfonodo mediastínico levemente aumentado de tamaño, de aspecto reactivo. Nódulo tiroídeo izquierdo de 8 mm

Impresión:
Patrón en vidrio esmerilado difuso que puede corresponder a un compromiso infeccioso atípico-viral y eventualmente una enfermedad intersticial relacionada a colagenopatía. Pequeño nódulo tiroídeo izquierdo.